TC de tórax

Antecedentes:
Serositis en estudio, lupus eritematoso sistémico.

Hallazgos:
Vía aérea principal permeable. No se observa focos de condensación ni nódulos pulmonares de morfología sospechosa. Disminución de volumen pulmonar bibasal con bandas atelectásicas en lóbulos inferiores y língula. Derrame pleural leve bilateral, discretamente mayor a izquierda. Grandes vasos mediastínicos permeables y de calibre normal. Corazón de tamaño conservado. Leve cantidad líquido pericárdico. Adenopatías cervicales inferiores, occipitales, prevasculares, paratraqueales superiores derechas, subcarinales, retrocrurales derechas e hiliares bilaterales, así como axilares y retropectorales, las mayores en la región axilar derecha de hasta 22 mm. No se observa lesiones óseas infiltrativas.

Impresión:
Leve derrame pleural bilateral. Adenopatías multicompartimentales. Atelectasias bibasales.